TC de tórax
Hallazgos: Tubo traqueal bien posicionado. Moderada cantidad de secreciones ocupando parte de la luz del bronquio derecho, e impactación mucosa en los bronquios basales de lóbulo inferior derecho. Pulmones poco insuflados con atelectasia pasiva de ambos lóbulos inferiores. Derrame pleural moderado bilateral, sin evidencia de encapsulamiento. La aorta torácica calibre normal con ateroma severo del segmento descendente con placas parcialmente calcificadas de superficie marcadamente irregular. Ateroma de los troncos supraaórticos con estenosis leve de arterias innominada y subclavia izquierda. Vía venosa yugular izquierda con extremo en vena cava superior, catéter de arteria pulmonar por vía yugular derecha con extremo en la rama principal derecha. Calcificación coronaria, stent en arteria DA. Focos de metaplasia adiposa en la pared anterior del VI.
Impresión diagnóstica: Impactación mucosa en bronquios basales del lóbulo inferior derecho. Derrame pleural bilateral asociado a atelectasia pasiva de lóbulos inferiores. Ateromatosis aórtica y coronaria, placas de superficie irregular en el segmento descendente.